Informe de TC de tórax

Antecedentes clínicos:
Tumor de cabeza de páncreas.

Hallazgos:
Vía aérea principal permeable. No se observa focos de condensación. Nódulos pulmonares bilaterales sólidos de distribución al azar (más de 10), los de mayor tamaño en los lóbulos superiores, a izquierda de 25 x 33 mm y a derecha de 20 x 15 mm. No se observa derrame pleural. Grandes vasos del mediastino permeables y de calibre conservado. Corazón de tamaño normal. Linfonodos mediastínicos de tamaño normal. Esqueleto torácico sin lesiones destructivas.

Impresión:
Nódulos pulmonares bilaterales sugerentes de implantes secundarios.